Hallazgos: Árbol traqueo-bronquial principal permeable. No se observa imágenes de condensación. Atelectasias subsegmentarias en lóbulos inferiores. Bronquiolectasia focal en el lóbulo medio. Nódulo calcificado en lóbulo superior derecho, benigno. Derrame pleural bilateral, mayor a izquierda y laminar a derecha. Moderado derrame pericárdico. Corazón tamaño normal. Prótesis valvular aórtica. Cambios postquirúrgicos en mediastino anterior, con leve cantidad de líquido, sin colecciones evidentes ni gas a este nivel. Grandes vasos mediastínicos de trayecto y calibre normales. Ateromatosis calcificada aórtica y arterias coronarias. Linfonodos mediastínicos paratraqueales inferiores izquierdos de hasta 9 mm. Esqueleto torácico sin lesiones traumáticas ni destructivas. Alambres continuos de esternotomía.
Impresión diagnóstica: Derrame pleural bilateral, mayor a izquierda y laminar a derecha. Atelectasias subsegmentarias en lóbulos inferiores. Moderado derrame pericárdico. Cambios postquirúrgicos en mediastino anterior. Ateromatosis aortocoronaria.